Hallazgos:
Árbol tráqueo-bronquial principal permeable. No se observa focos de condensación. Los dos nódulos y la opacidad nodular periférica del segmento apicoposterior del LSI, ya descritas en estudio previo, se mantienen de forma y tamaño similar, sin cambios. No han aparecido focos de condensación. Superficies pleurales y pericardio sin alteraciones. Corazón de tamaño normal. Grandes vasos mediastínicos de trayecto y calibre normales. No se observa linfonodos mediastínicos aumentados de tamaño. Esqueleto óseo sin lesiones destructivas evidentes.

Impresión:
Nódulos pulmonares, sin cambios respecto de estudio previo.